Hallazgos:
Vía aérea principal permeable. Focos de vidrio esmerilado y condensaciones bilaterales, de distribución predominantemente periférica y en menor medida centrales, asociados a bandas parenquimatosas. No se observa derrame pleural. Corazón de tamaño normal. Pericardio sin alteraciones. Grandes vasos mediastínicos de trayecto y calibre normales. No se observan linfonodos aumentados de tamaño. Esqueleto torácico sin lesiones traumáticas ni infiltrativas evidentes. Incidentalmente en abdomen se observa esteatosis hepática y lesiones hipodensas hepáticas, con densidad líquida, de aspecto quístico.

Impresión diagnóstica:
Los focos de vidrio esmerilado y condensaciones descritos son altamente sospechosos de neumonía COVID-19.